Informe de TC de tórax

Hallazgos:
Árbol traqueo-bronquial principal permeable. Pulmones con enfisema centrolobulillar leve, con áreas de enfisema paraseptal leve, de distribución apical bilateral. En segmento apical derecho se observan bulas hasta 62 mm y bula de 36mm en segmento anterior del lóbulo superior izquierdo. Impresiona sin progresión. Pequeños nódulos pulmonares bilaterales sin cambios. El mayor de ellos en la periferia del segmento basal lateral izquierdo, sólido, ovalado, de bordes netos, homogéneo y de 7 mm (Imagen 235) Se observan opacidades reticulares en aspecto posterosuperior de ambos pulmones, que han disminuido respecto a examen previo. Sin imágenes de condensación. Superficies pleurales y pericardio sin alteraciones. Corazón de tamaño normal. Grandes vasos mediastínicos de trayecto y calibre normales. Pequeña placa calcificada en cayado aórtico y origen de subclavia izquierda. Ateromatosis de aorta descendente en su porción abdominal. Linfonodos hiliares y mediastínicos de tamaño normal. Esqueleto torácico con mínimos cambios degenerativos en columna dorsal. Hernia de la línea blanca.

Impresión:
Nódulos pulmonares sólidos estables, el mayor de ellos 7 mm en el lóbulo inferior izquierdo. Enfisema pulmonar. Ateromatosis aórtica